Informe de TC de tórax

Hallazgos:
Vía aérea principal permeable. Engrosamiento leve difuso de las paredes bronquiales. Leve enfisema pulmonar paraseptal y centrolobulillar. Nódulos pulmonares bilaterales periféricos pequeños, otros subpleurales de hasta 11 mm y un nódulo sólido peribroncovascular con broncograma aéreo, con algunos contornos lobulados y otros espiculados en el segmento superior del lóbulo inferior derecho de 16 mm. No se observa derrame pleural. Grandes vasos mediastínicos de calibre conservado. Placas de ateroma parcialmente calcificadas parietales aórticas. Tiroides aumentada de tamaño, especialmente el lóbulo derecho, que presenta algunas calcificaciones gruesas. No se observa adenopatías. Corazón de tamaño conservado. Calcificaciones en arterias coronarias. No se observa derrame pericárdico. No se observa lesiones óseas de carácter agresivo. Mínima aerobilia.

Impresión:
Nódulo pulmonar del lóbulo inferior derecho, de carácter sospechoso de una lesión neoplásica. Pequeños nódulos pulmonares bilaterales de naturaleza indeterminada. Enfisema pulmonar. Bocio. Ateromatosis aortocoronaria.